TC de tórax
Hallazgos: Árbol traqueo-bronquial principal permeable. Pulmones adecuadamente insuflados, sin imágenes de condensación ni nódulos sospechosos. Superficies pleurales y pericardio sin alteraciones. Corazón de tamaño normal. Grandes vasos mediastínicos de trayecto y calibre normales. No se observan linfonodos mediastínicos aumentados de tamaño. Esqueleto torácico sin lesiones de aspecto traumático ni infiltrativo. En este estudio no dirigido, se identifica un defecto de llene central en la rama de la arteria pulmonar para el segmento basal anteromedial del lóbulo inferior izquierdo. No se observan signos de sobrecarga del VD.
Impresión: Tromboembolismo pulmonar de aspecto reciente, que compromete la rama arterial para el segmento basal anteromedial del lóbulo inferior izquierdo, no asociado a signos de sobrecarga ventricular derecha. Resto del estudio sin hallazgos patológicos.